TC de tórax

Hallazgos:
Adecuada opacificación de arterias pulmonares. No se identifican defectos intraluminales sugerentes de tromboembolismo pulmonar. Árbol tráqueo-bronquial principal permeable, con leve engrosamiento bronquial y traquea de eje mayor anteroposterior (en sable) Pulmones bien insuflados, presentando tenues áreas de vidrio esmerilado en lóbulo medio e inferior derecho, de predominio en segmento basal medial. Pequeños nódulos pulmonares de aspecto indeterminado, de 6 mm y 5mm en segmento anterior del lóbulo superior izquierdo, de 3mm en segmento lingular y de 4mm en lóbulo medio No se observa derrame pleural. No se observa linfonodos mediastínicos aumentados de tamaño. Grandes vasos mediastínicos de trayecto y calibre normal. Tronco de arteria pulmonar dentro de limites normales. Calcificaciones parietales aórticas. No se evidencia dilatación de arterias bronquiales. Cámaras cardiacas de adecuada amplitud Espondilosis toráxica.

Impresión:
Tenues imágenes en vidrio esmerilado compatibles con relleno alveolar parcial, puede corresponder a hemorragia alveolar. Nódulos pulmonares de naturaleza indeterminada. Algunos signos sugerentes de enfermedad pulmonar obstructiva crónica. Ateromatosis cálcica aórtica. Espondilosis toráxica